Tomografía computada de tórax

Hallazgos:
Ascenso del hemidiafragma derecho. Persiste extensa masa mediastínica, de límites mal definidos y realce heterogéneo, con áreas hipodensas, que ha disminuido significativamente de tamaño respecto a estudios previos. Dicha masa determina compromiso de la rama arterial pulmonar para el lóbulo superior. Pequeños trombos subsegmentarios arteriales pulmonares en lóbulos inferiores, de menor tamaño. El tronco de la arteria pulmonar es de calibre normal. Aorta torácica permeable y de calibre conservado. Defectos de llene excéntricos que comprometen las venas yugular interna, subclavia y braquiocefálica izquierda y se extienden a la vena cava superior, que presenta un lumen filiforme hasta llegar a la aurícula derecha. Desarrollo de circulación venosa colateral en la pared torácica anterior y lateral a izquierda. Derrame pleural moderado a derecha y laminar a izquierda, de significativa menor cuantía que en estudio previo. No se observa neumotórax. También ha disminuido el compromiso parenquimatoso derecho, persistiendo focos de condensación nodulares periféricos en el lóbulo superior y áreas en vidrio esmerilado de distribución central. Disminución de tamaño de las adenopatías supraclaviculares y mediastínicas bilaterales. Corazón de tamaño normal. Leve cantidad de líquido pericárdico.

Impresión:
Trombosis venosa yugular interna, subclavia y braquiocefálica izquierda, con extensión a vena cava superior. Masa mediastínica superior de menor tamaño que en estudios previos, con compromiso de arteria pulmonar para el lóbulo superior y vena cava superior. Focos de condensación y opacidades en vidrio esmerilado pulmonares derechos de menor cuantía. Derrame pleural moderado derecho y laminar izquierdo en disminución. Resto del estudio sin variaciones significativas.